TC de tórax

Hallazgos:
Árbol tráqueo bronquial principal permeable. Foco de condensación en el segmento apical del lóbulo superior derecho de distribución peribroncovascular con un componente en vidrio esmerilado mas periférico. No se observan otros focos de condensación ni nódulos sospechosos. Superficies pleural y pericardio sin alteraciones. Corazón de tamaño normal. Calibre de la arteria pulmonar normal mide 27 mm de diámetro. No se observan linfonodos mediastínicos aumentados de tamaño. Grandes vasos mediastínicos de trayecto y calibre conservado. No se identifican lesiones óseas destructivas.

Impresión:
Foco de condensación del lóbulo superior derecho compatible con neumonía.